Descripción de hallazgos: Vía aérea central principal permeable. Múltiples focos de opacidad en vidrio esmerilado y otros de relleno alveolar, algunos de morfología algo redondeada y de localización predominante periférica. También hacia el aspecto posterior de ambos campos pulmonares se aprecian focos de condensación subpleurales en banda, asociados a engrosamiento de los septos. Dos quistes aéreos aislados menores de 8mm, en lóbulos superior e inferior derecho. Grandes vasos mediastínicos de calibre conservado. Corazón de tamaño normal. Superficies pleurales y pericardio sin alteraciones. Algunas adenopatías hiliares derechas de hasta 12 mm. Linfonodo paraesofágico inferior izquierdo de 6 mm. Esqueleto torácico sin lesiones agresivas evidentes. Disminución de altura de un cuerpo vertebral lumbar alto. Nódulo tiroideos derecho hipodenso de 6mm.
Impresión: Hallazgos altamente sospechosos de neumonía Covid 19. Adenopatías hiliares derechas. Nódulo tiroideo derecho.